HALLAZGOS:
Leve derrame pleural basal derecho. Colección pleural en el hemitórax derecho en el tercio superior que se extiende por la convexidad y la región posterior. Su grosor máximo es de 2.3 cm. y su longitud 11 cm. La densidad es de hasta 47 UH. Bandas atelectásicas bilaterales. Leve condensación subpleural basal posterior izquierda. Leve derrame pleural izquierdo. Cambios post quirúrgicos de cirugía de re-vascularización miocárdica. Colección retroesternal de 13 cm. de longitud x 3 cm. de espesor, con densidad en rango líquido, con pared que capta contraste endovenoso. Nódulo tiroídeo izquierdo de 17 mm.

IMPRESIÓN:
Colección residual pleural en la región superior del hemitórax derecho. Leve derrame pleural bilateral. Leve condensación basal posterior izquierda. Colección retroesternal. Cirugía de re-vascularización miocárdica. Nódulo tiroídeo izquierdo.